TC DE TÓRAX

HALLAZGOS:
Examen con artefacto de movimiento, lo que dificulta la interpretación de las imágenes. Árbol traqueo-bronquial principal permeable. No se observan imágenes de condensación. Pequeño nódulo de 4 mm, poligonal, en el segmento lateral del LM. Atelectasias subsegmentarias bibasales, posiblemente secundarias a hipoinsuflación. Superficies pleurales y pericardio sin alteraciones. Corazón de tamaño normal. Grandes vasos mediastínicos de trayecto y calibre normales. No se observan linfonodos mediastínicos aumentados de tamaño. Esqueleto torácico sin lesiones traumáticas ni infiltrativas evidentes.

IMPRESIÓN:
Pequeño nódulo pulmonar derecho de naturaleza indeterminada.